DESCRIPCIÓN DE HALLAZGOS:
Vía aérea central permeable. Leve dilatación bronquial y bronquiolar cilíndrica bilateral, mayor en los lóbulos inferiores. No identifico focos de condensación. Nódulo subsólido de 9 mm en el segmento superior del LII, estable en tamaño desde 2014 (imagen 183). Otros pequeños nódulos bilaterales menores de 4 mm que tampoco han variado. Tenue retículo periférico en segmentos superiores y basales posteriores de los lóbulos inferiores y basal lateral a derecha, sin panalización, similar a enero de 2020. Mínimo enfisema pulmonar centroacinar y paraseptal leve. No identifico derrame pleural ni neumotórax. Corazón de tamaño normal. Calcificaciones en arterias coronarias. Grandes vasos mediastínicos permeables y de calibre normal. Placas de ateroma parcialmente calcificadas aórticas y en troncos supraaórticos, con estenosis de aproximadamente 50% de calibre del lumen del origen de la arteria subclavia izquierda. Imagen ovalada con densidad líquida, bien delimitada, homogénea, ubicada en mediastino prevascular derecho, mide 10 x 22 x 54 mm, sin alteraciones del tejido circundante, impronta la vena innominada, no estaba en 2014 pero permanece sin cambios respecto a Enero. No observo adenopatías mediastínicas ni axilares. Sin evidencia de lesiones óseas de aspecto agresivo. Riñones con grosor del parénquima disminuido, mayor a derecha.

IMPRESIÓN:
Enfermedad pulmonar intersticial con patrón indeterminado para UIP. Nódulos pulmonares estables desde 2014. Enfisema pulmonar. Lesión quística mediastínica prevascular derecha, sin cambios respecto a estudio de enero de 2020. Ateromatosis aortocoronaria y de troncos supraaórticos.